TC de tórax

Hallazgos:
Examen técnicamente adecuado con buena opacificación de la arteria pulmonar y sus ramas. Pequeño defecto de llene central parcialmente oclusivo en rama subsegmentaria apicoposterior del LSI. Otros pequeños defecto de llene lineales centrales no oclusivo en el origen de las ramas segmentarias basal anterior y lateral del LID. Tronco de la arteria pulmonar mide 24 mm. Grandes vasos mediastínicos de trayecto y calibre normal. Placas de ateroma mixtas en aorta y troncos supraaórticos, destaca placa en arco aórtico y otra en aorta descendente hipodensas de márgenes irregulares, de aspecto inestable. Placa blanda en el origen de la AMS. Catéter doble lumen yugular derecho con extremo distal en orejuela derecha. Corazón de tamaño normal, con relación VD/VI < a 1. No se observa derrame pericárdico. Calcificaciones coronarias. Calcificación pleural posterior izquierda, inespecífica. Calcificación epifrénica anterior derecha de 9 mm de aspecto residual. No se observa adenopatías mediastínicas. Vía aérea central permeable. Engrosamiento de las paredes bronquiales, mayor en lóbulos inferiores. Tapones mucosos periféricos. Bandas atelectásicas bibasales. No se observa focos de condensación. Tenue retículo subpleural posterior de lóbulos inferiores de aspecto hipoventilatorio. Nódulos calcificados bilaterales benignos. No se observa nódulos sospechosos. Leve enfisema centroacinar. No se observa lesiones óseas de aspecto agresivo. Secuela de fractura del aspecto anterior del cuarto arco costal izquierdo. Signos de nefropatía crónica.

Impresión diagnóstica:
Tromboembolismo pulmonar segmentario basal derecho y subsegmentario apicoposterior izquierdo, de aspecto agudo y sin signos de sobrecarga derecha. Sin evidencia de neumonía. Signos de enfermedad de la vía aérea pequeña. Leve enfisema pulmonar. Ateromatosis aortocoronaria y supraaórtica, con placas de aspecto inestable según lo descrito. Signos de nefropatía crónica.